Informe de TC de tórax
Descripción de hallazgos: Árbol tráqueo-bronquial principal permeable. Engrosamiento de pared bronquial. Bronquiectasias quisticas y en racimo en el lóbulo medio y en ambos lóbulos superiores asociadas a cambios cicatriciales y disminución de volumen, lo anterior asociado a impactaciones mucosas distales de menor magnitud que en estudio previo. Atelectasia cicatricial del lóbulo inferior izquierdo, con bronquiectasias con algunas con nivel líquido en su interior. Patrón de atenuación en mosaico bilateral, sin cambios. No se identifican nódulos mayores de 4 mm. Superficie pleural y pericardio sin alteraciones. Corazón aumentado de tamaño. Tronco de la arteria pulmonar dilatado, mide hasta 51mm. Ateromatosis cálcica aórtica. No se identifica linfonodos mediastínicos aumentados de tamaño. Esqueleto óseo torácico sin lesiones traumáticas ni infiltrativas evidentes. Incidentalmente se observa neumoperitoneo.
Impresión: Bronquiectasias bilaterales de similar magnitud. Atelectasia cicatricial del lóbulo inferior izquierdo. Signos de bronquiolitis constrictiva. Hipertensión pulmonar. Neumoperitoneo.